INFORME DE TC DE TÓRAX
HALLAZGOS: Árbol tráqueo-bronquial principal permeable, con presencia de escasas secreciones a nivel de la tráquea, carina y ambos bronquios fuentes proximales. Grandes vasos mediastínicos de trayecto sin alteraciones. Se identifican múltiples defectos de llene centrales en el territorio de la arteria pulmonar y sus ramas segmentarias compatibles con trombos ya descritos en Angio-TC del 24 Junio, sin cambios significativos. El tronco de la arteria pulmonar se encuentra aumentado de calibre, mide 34 mm, ya visualizado en examen previo. La raíz de la Aorta mide 34 mm y la Aorta descendente mide 26 mm, ambas dentro de límites normales. Corazón de tamaño normal. Relación VD/VI menor a 1. Ateromatosis cálcica aortocoronaria. Han aparecido nuevas opacidades parcheadas en vidrio esmerilado de distribución bronco céntrica, de predominio central y apical asociado a tenues focos de relleno alveolar, con mayor compromiso de ambos lóbulos superiores y presencia de imágenes parcheadas en lóbulo medio, língula y ambos lóbulos inferiores no presentes en examen previo. Presencia de atelectasias subsegmentarias bibasales. Leve derrame pleural bilateral, con densidad de líquido, asociado a atelectasias pasivas de ambos lóbulos inferiores. No se observa derrame pericárdico No se observa linfonodos mediastínicos aumentados de tamaño. Presencia de placas ateromatosas, algunas de ellas calcificadas a nivel de los vasos supraaórticos, cayado Aórtico y arterias coronarias. Acuñamiento anterior del cuerpo vertebral de T6, sin cambios.
IMPRESIÓN: Las opacidades parcheadas descritas en el parénquima pulmonar pueden estar dentro del contexto de hemorragia alveolar dentro de otros diagnósticos diferenciales, correlacionar con antecedentes clínicos. Signos de tromboembolismo pulmonar ya informado en examen previo, sin cambios significativos. Leve derrame pleural bilateral. Aumento de calibre del tronco de la arteria pulmonar, sin cambios. Ateromatosis de vasos supra aórticos, cayado Aórtico y arterias coronarias. Fractura por aplastamiento del cuerpo vertebral de T6